Tomografía computada de tórax

Hallazgos:
Signos de trombosis venosa crónica de venas yugulares con estenosis significativa, mayor derecha. Disminución del calibre de troncos de braquiocefálicos secundaria también la trombosis venosa, mayor en el lado izquierdo. Moderada circulación colateral por pared torácica y el mediastino. Vena cava superior e inferior de calibre normal. Corazón de tamaño normal. No se identifican trombos intracavitarios. Aorta torácica de trayecto calibre conservado. Placas de ateroma calcificadas en la pared aórtica y en arterias coronarias. Aorta abdominal con placas de ateromas, sin dilatación o estenosis. Arteria abdominales permeables. Disminución de calibre de la vena ilíaca común izquierda. Signos de trombosis aguda caracterizado por disminución de la densidad del lúmen y dilatación de la región proximal que se extiende hacia la vena ilíaca externa y aparentemente la vena femoral. La vena ilíaca derecha se observa permeable. A la altura del muslo la vena femoral derecha presenta tenue hipodensidad que puede corresponder también a trombosis, que se confunde con artefactos lineales de la prótesis de cadera. Parénquima pulmonar sin focos de condensación o nódulos. Hígado sin lesiones focales. Vesícula y vía biliar normales. Páncreas y glándulas suprarrenales normales. Bazo con secuelas de un infarto previo. Riñones disminuidos de tamaño con pequeños quistes bilaterales. Pequeña calcificación inferior en el riñón derecho No se observan adenopatías retroperitoneales. Pequeña colección líquida anterior en la pelvis de 10 mm de grosor. Cambios inflamatorios de pared abdominal y gas en el tejido subcutáneo. Aumento de densidad del tejido celular subcutáneo en muslo izquierdo.

Impresión diagnóstica:
Signos de trombosis venosa crónica yugular bilateral y troncos braquiocefálicos. Circulación colateral secundaria. Signos de trombosis subaguda en vena ilíaca izquierda. Posible trombosis femoral. Dado los artefactos por la prótesis de cadera, se sugiere evaluar este segmento con eco-Doppler Pequeña colección intraabdominal de la pelvis.